TC de tórax
Hallazgos: El examen muestra esófago torácico de paredes levemente engrosadas de forma difusa, y con contenido hidroaéreo al momento de examen. Existe un engrosamiento mal delimitado a nivel de la unión gastro esofágica. No se demostró ganglios mediastínicos mayores de 10 mm. Tráquea y bronquios principales permeables, engrosamiento de las paredes bronquiales hacia ambos lóbulos inferiores mayor izquierda, en el LII se observan múltiples opacidades pulmonares en árbol en brote, agrupadas, confluyendo en un pequeño foco de consolidación, de aspecto inflamatorio infeccioso. Secuela parenquimatosa retráctil y parcialmente calcificada en el segmento posterior del lóbulo superior derecho. Moderado enfisema pulmonar de distribución preferente centrolobulillar, homogénea. No observo nódulos pulmonares sospechosos. Compromiso difuso del esqueleto torácico. Caracterizado por pequeñas lesiones nodulares escleróticas.
Impresión: Compromiso difuso del esqueleto torácico sugerente de implantes secundarios. Secuela parenquimatosa LID. Focos de bronquiolitis de aspecto inflamatorio - infeccioso de LII. Moderado enfisema.